Tomografía computada de tórax
Hallazgos: Árbol traqueo-bronquial principal permeable. Discreto engrosamiento bronquial difuso. Tenues opacidades en vidrio esmerilado periféricas en los segmentos basales posterior, lateral y medial del lóbulo inferior derecho y basales posterior y lateral del lóbulo inferior izquierdo, asociadas a pequeñas densidades centrolobulillares. No se observan focos de condensación. Pequeño nódulo sólido de 4 mm en el segmento basal lateral del lóbulo inferior derecho endobronquiolar. Nódulo en vidrio esmerilado en el segmento apical del lóbulo superior derecho de 6 mm (69). Superficies pleurales y pericardio sin alteraciones. Corazón de tamaño normal. Calcificaciones coronarias. Grandes vasos mediastínicos de trayecto y calibre normales. No se observan adenopatías mediastínicas, algunos linfonodos calcificados. Esqueleto torácico sin lesiones de aspecto agresivo. Nódulo sólido de 18 mm paratraqueal izquierdo. Nefrolitiasis derecha no obstructiva de 5 mm.
Impresión diagnóstica: Tenues opacidades en vidrio esmerilado de lóbulos inferiores, de aspecto inflamatorio. Nódulo en vidrio esmerilado apical derecho y pequeño nódulo sólido en el lóbulo inferior derecho, indeterminados, se sugiere controlar en 6 a 12 meses. Calcificaciones coronarias. Nódulo cervical inferior izquierdo, inespecífico, que puede ser mejor caracterizado con ultrasonido.